Informe de TC de tórax
Hallazgos: Árbol tráqueo-bronquial principal permeable. No se observa imágenes de condensación. Cisura accesoria en el lóbulo superior izquierdo como variante anatómica. No se observa derrame pleural ni neumotórax. Corazón de tamaño normal. No se observa linfonodos mediastínicos aumentados de tamaño. Linfonodo cervical inferior izquierdo de 16 mm. Disminución de calibre del tronco venoso braquiocefálico izquierdo. Desarrollo de circulación colateral en pared torácica, especialmente a izquierda y en mediastino superior. Catéter venoso yugular derecho con extremo en aurícula derecha con un trombo pericateter. Pequeña hernia hiatal por deslizamiento.
Impresión diagnóstica: Adenopatía cervical inferior izquierda. Pequeños nódulos paracisurales bilaterales de naturaleza indeterminada, que pudieran corresponder a linfonodos intrapulmonares. Probable trombosis crónica de tronco venoso braquiocefálico izquierdo.